Informe de TC de tórax
Hallazgos: Árbol tráqueo-bronquial principal permeable. Grandes vasos mediastínicos de trayecto y calibre normal. Pulmones bien insuflados, sin imágenes de condensación ni nódulos. Atenuación pulmonar inhomogenea. Disminución de volumen de pulmón izquierdo. Bandas atelectásicas bibasales, en lóbulo medio y superior izquierdo. El derrame pleural derecho es de menor cuantía y presenta reexpansión del lóbulo inferior derecho. Actualmente no se observa derrame pleural izquierdo. No se demuestra neumotorax. No se observa linfonodos mediastínicos aumentados de tamaño. Corazón de tamaño normal. Sonda nasogástrica.
Impresión: Derrame pleural derecho de menor cuantía que en examen previo. Resolucion del derrame izquierdo. Atelectasia parcial del LII. Atenuación pulmonar en mosaico.